Tomografía computada de tórax
Hallazgos: Árbol traqueo-bronquial principal permeable. Engrosamiento difuso de las paredes bronquiales. Mayor expansión pulmonar bilateral. Persisten elementos parenquimatosos fibróticos bilaterales, sin cambios significativos. Nódulos cisurales bilaterales y de la língula sin variaciones. No han aparecido focos de condensación. Línea venosa central derecha con extremo distal en vena cava superior. Derrame pleural bilateral leve mayor a izquierda. Cardiomegalia. Cámaras cardiacas con relación VD/VI < 1. Persiste moderado derrame pericárdico, con menor realce de las hojas pericárdicas. Aumento de calibre del tronco arteria pulmonar, mide 37 mm. Calcificaciones parietales aórticas. Persisten adenopatías mediastínicas de hasta 12 mm. Esqueleto torácico sin lesiones destructivas.
Impresión: Derrame pleural bilateral leve. Resto sin cambios significativos.